Descripción de hallazgos: Examen limitado por artefacto de movimiento respiratorio y adquisición en espiración. Traquea y bronquios principales permeables. Leve derrame pleural bilateral, asociado a atelectasia parcial de los lóbulos inferiores. En segmento apical del lóbulo superior derecho, hacia la periferia se identifica un nódulo de 2 mm. No se observa nódulos sospechosos. Opacidades en vidrio esmerilado periféricas y basales, probablemente secundarias a hipoinsuflación pulmonar. Corazón de tamaño normal. Pericardio sin alteraciones. Grandes vasos mediastínicos de calibre conservado. El tronco de la arteria pulmonar mide 22 mm. Placas de ateroma calcificadas en arterias coronarias. Algunos linfonodos mediastínicos menores de 10 mm. Severos cambios degenerativos en articulación glenohumeral izquierda. Fracturas costales derechas de aspecto antiguo.
Impresión diagnóstica: Leve derrame pleural bilateral, asociado a atelectasia parcial de los lóbulos inferiores. Ateroesclerosis de arterias coronarias.